TC de tórax

Descripción de hallazgos:
Examen técnicamente adecuado, con buena opacificación de la arteria pulmonar y sus ramas. No se observan defectos de llene en el árbol arterial pulmonar compatibles con trombos. Tronco de la arteria pulmonar de 27 mm de diámetro. Cámaras cardiacas de tamaño conservado, con relación VD/VI < 1. Grandes vasos mediastínicos sin alteraciones. No se observan linfonodos mediastínicos aumentados de tamaño. Superficies pleurales y pericardio sin alteraciones. Árbol traqueo-bronquial principal permeable. No se observan imágenes de condensación ni nódulos. Cambios postquirurgicos en segmento basal posterior del lóbulo inferior izquierdo, sin cambios.

Impresión:
Examen sin evidencias de tromboembolismo pulmonar. Cambios postquirurgicos en segmento basal posterior del lóbulo inferior izquierdo, sin cambios.